INFORME DE TC DE TÓRAX

DESCRIPCIÓN DE HALLAZGOS:
Árbol tráqueo-bronquial principal permeable. Persisten las opacidades focales en segmento superior del lóbulo inferior izquierdo, una de ellas (imagen 57) de menor tamaño y densidad, actualmente corresponde a una imagen lineal de 7 mm; la otra opacidad (imagen 64) es de mayor definición y densidad, mide 6 mm. No se observa imágenes de condensación. Finas opacidades lineales y reticulares periféricas bibasales. Atelectasias subsegmentarias en el lóbulo medio. Superficies pleurales y pericardio sin alteraciones. Silueta cardíaca de tamaño normal. Grandes vasos mediastínicos de trayecto y calibre normales. Reservorio de quimioterapia en el plano subcutáneo de la región infraclavicular derecha con catéter cuyo extremo distal se encuentra en aurícula derecha. No se observa linfonodos mediastínicos aumentados de tamaño. Esqueleto torácico sin lesiones traumáticas ni destructivas. Espondilosis dorsal. Pequeños nódulos hipodensos de la glándula tiroides.

IMPRESIÓN:
Control de opacidades nodulares en el lóbulo inferior izquierdo, una de ellas de tamaño y otra de mayor tamaño. Escaso cambios fibróticos pulmonares bibasales.